TC DE TÓRAX

HALLAZGOS:
Examen técnicamente adecuado, con buena opacificación de la arteria pulmonar y sus ramas. No se observan defectos de llene en el árbol arterial pulmonar compatibles con trombos. Tronco de la arteria pulmonar de 32 mm de diámetro. Corazón aumentado de tamaño, a expensas de cámaras cardiacas derechas, con relación VD/VI mayor 1. Grandes vasos mediastínicos sin alteraciones, con placas calcicas parietales en arco aórtico. No se observan linfonodos mediastínicos aumentados de tamaño. Árbol traqueo-bronquial principal permeable. Focos de condensación bibasales, mayor a derecha. Finas bandas atelectásicas izquierdas. Esqueleto torácico sin lesiones. Bocio difuso. Incidentalmente se observan nódulos suprarrenales bilaterales, de naturaleza indeterminada.

IMPRESIÓN:
Examen sin evidencias actuales de tromboembolismo pulmonar. Focos de condensación bibasales, mayor a derecha. Aumento de calibre del tronco de la arteria pulmonar. Cardiomegalia a expensas a expensas de cámaras cardiacas derechas. Bocio difuso. Incidentalmente se observan nódulos suprarrenales bilaterales, de naturaleza indeterminada.